TC de tórax

Descripción de hallazgos:
Árbol traqueo-bronquial principal permeable. Engrosamiento bronquial difuso. Pulmones adecuadamente insuflados, sin imágenes de condensación ni nódulos. Algunos lobulillos de atrapamiento aéreo en el lóbulo superior izquierdo y lóbulos inferiores. Superficies pleurales y pericardio sin alteraciones. Corazón de tamaño normal. Calcificaciones coronarias. Grandes vasos mediastínicos de trayecto y calibre normales. Ateromatosis cálcica del arco aórtico y vasos supraaórticos. No se observan linfonodos mediastínicos aumentados de tamaño. Esqueleto torácico sin lesiones de aspecto agresivo.

Impresión diagnóstica:
Examen sin evidencia de diseminación torácica. Ateromatosis aortocoronaria. Algunos signos de enfermedad de la vía aérea pequeña.